Hallazgos:
Pulmones regularmente insuflados. Tubo endotraqueal con extremo distal a 3.7 cm de la carina. Condensación subsegmentaria bibasal con derrame pleural laminar. No se observa otros focos de condensación. No se observa neumotórax. Dos catéteres centrales, ambos que ingresan por vena yugular derecha. Corazón de forma y tamaño normales. No se observa derrame pericárdico. Aorta torácica y vasos principales permeables. Artera pulmonar permeable. Sonda enteral con extremo distal en asas de intestino.

Impresión diagnóstica:
Condensación bibasal subsegmentaria, con derrame pleural laminar.